Tomografía computada de tórax

Hallazgos:
Se logra adecuado contraste a nivel de arteria pulmonar y ramas segmentarias. No se observan defectos de llene sugerentes de trombos. Arteria pulmonar a nivel de la bifurcación de calibre normal. Cámaras cardiacas de tamaño normal, sin desviación de septo y con relación VD/VI menor a 1. Árbol tráqueo-bronquial principal permeable. Grandes vasos mediastínicos de trayecto y calibre normal. Pulmones bien insuflados, sin imágenes de condensación ni nódulos. Fenómeno hipoventilatorios en posiciones dependientes. No se observa derrame pleural. No se observa linfonodos mediastínicos aumentados de tamaño. Algunos de ellos subcarinales calcificados.

Impresión diagnóstica:
Examen negativo para tromboembolismo pulmonar.